Informe de TC de tórax

Hallazgos:
Examen con adecuada opacificación de la edad del tronco arteria pulmonar y sus ramas, sin evidencia de defectos de llene compatibles con trombos. Dilatación de la aorta ascendente de hasta 51 mm, sin cambios. Restantes grandes vasos mediastínicos de calibre normal. El tronco de la arteria pulmonar mide 26 mm. Ateromatosis aórtica y de vasos supraaórticos. Corazón aumentado de tamaño, con relación VD/VI menor a 1. Ateromatosis coronaria. No se observa derrame pleural ni pericárdico. No se observan linfonodos mayores de 10 mm. Vía aérea principal permeable. Leve engrosamiento bronquial, sin cambios. Focos de vidrio esmerilado que comprometen todos los lóbulos pulmonares, algunos de forma redondeada, de distribución predominantemente periférica. Bandas atelectásicas bilaterales. Ya no es evidente el nódulo de 7 mm presente en el lóbulo medio en el estudio de 31/08/18. Leve enfisema paraseptal, trazas de enfisema centroacinar y escasos quistes pulmonares, sin cambios. Lesión osteolítica que compromete el aspecto posterior del sexto y séptimo arcos costales izquierdos, de mayor tamaño, actualmente mide 99 x 55 mm (antes 65 x 43 mm). Lesión lítica en el cuerpo de T9, de mayor tamaño, actualmente mide 21 mm (antes 13 mm). Lesiones escleróticas en el aspecto posterior de la tercera costilla derecha y lateral de la séptima costilla izquierda, sin cambios, ambos de aspecto no agresivo. Nódulo suprarrenal derecho de 10 mm, sin cambio significativos.

Impresión:
Examen sin evidencia de tromboembolismo pulmonar. Neumonía multifocal, con patrón sugerente de COVID-19. Lesiones líticas del sexto y séptimo arcos costales izquierdos y del cuerpo T9, compatibles con metástasis, de mayor tamaño. Dilatación de la aorta ascendente, sin cambios. Cardiomegalia. Ateromatosis aortocoronaria. Leve enfisema pulmonar, sin cambios. Nódulo suprarrenal derecho, sin variaciones.